TC de tórax
Hallazgos: Tubo traqueal bajo, con extremo distal a 10 mm de la carina. Árbol traqueo-bronquial principal permeable. Engrosamiento bronquial difuso. Atelectasia parcial de los lóbulos pulmonares inferiores y otras atelectasias subsegmentarias bilaterales. Zonas de engrosamiento del intersticio interlobulillar y algunas pequeñas áreas parcheadas de opacidades en vidrio esmerilado de predominio en los lóbulos pulmonares superiores. Nódulos pulmonares calcificados bilaterales hasta 10 mm. Moderado derrame pleural bilateral, mayor a derecha. Corazón impresiona globuloso y aumentado de tamaño. Sin derrame pericárdico. Grandes vasos mediastínicos de trayecto y calibre normales. Extensa ateromatosis aortocoronaria. No se observan linfonodos mediastínicos aumentados de tamaño. Esqueleto torácico sin lesiones traumáticas ni infiltrativas evidentes. Lesión hipodensa hepática derecho de 25 mm, sugerente de quiste. Líquido periesplénico. Imagen redondeada con densidad líquida de 6 cm situada entre la cola del páncreas y el polo inferior del bazo. Lesión hipodensa renal izquierda, con densidad grasa, de 15 mm, sugerente de angiomiolipoma.
Impresión: Cardiomegalia, derrame pleural de moderada cuantía bilateral, y engrosamiento intersticial sugerentes estar en contexto congestivo. Atelectasia parcial de los lóbulos inferiores. Pequeñas opacidades en vidrio esmerilado bilaterales que pueden tener un origen inflamatorio - Infeccioso. Lesión hipodensa entre la cola del páncreas y el polo inferior del bazo, que se sugiere caracterizar dirigidamente.